Informe de TC de tórax

Hallazgos:
Vía aérea principal permeable. Engrosamiento de las paredes bronquiales con tapones mucosos de predominio en lóbulos inferiores. Bronquiectasias varicosas y quísticas de predominio en lóbulo medio y, en menor medida, en lóbulos inferiores. Atelectasia completa del lóbulo medio, parcial de la língula y segmentarias medial del lóbulo inferior derecho y anteromedial del lóbulo inferior izquierdo. Múltiples nódulos centrolobulillares, parcialmente confluentes y con morfología en árbol en brote, que compromete todos los lóbulos pulmonares, predominantemente en lóbulos inferiores y segmentos anteriores de lóbulos superiores. Nódulos sólidos de 6 y 8 mm en segmento anterior del lóbulo superior derecho (imágenes 72 y 87). Leve enfisema paraseptal y trazas de centroacinar. Superficies pleurales sin alteraciones. Corazón de tamaño normal. Calcificaciones coronarias y en el plano valvular mitral. Pericardio fino. Tronco de la arteria pulmonar mide 31 mm. Aorta torácica de calibre normal. Placas de ateroma cálcicas parietales aórticas y en troncos supraaórticos. No se observa adenopatías mediastínicas ni axilares. Signos de daño hepático crónico. Pequeña hernia de Bochdalek derecha y Morgagni no complicadas. No se observa lesiones óseas de aspecto agresivo.

Impresión:
Bronquiolitis infecciosa. Considerar micobacterias dentro del diagnóstico diferencial. Bronquiectasias varicosas y quísticas bilaterales. Atelectasia completa del lóbulo medio y segmentarias lingular y en lóbulos inferiores. Leve enfisema pulmonar. Leve dilatación de la arteria pulmonar que puede estar en contexto de hipertensión pulmonar. Ateromatosis aortocoronaria y supraaórtica. Degeneración esclerótica valvular mitral. Daño hepático crónico.